TC de tórax

Descripción de hallazgos:
Árbol traqueo-bronquial principal permeable. Leve dilatación bronquial cilíndrica en el lóbulo medio. En el segmento basal posterior del lóbulo inferior izquierdo persiste dilatación de algunas estructuras bronquiales que presentan contenido denso. No se identifica conexión con la vía aérea principal y se aprecia menor densidad del parénquima pulmonar adyacente y menor número de estructuras vasculares. No presenta cambios significativos en comparación con el examen previo. No se observan focos de condensación ni nódulos sospechosos. Nódulo con calcificación puntiforme sin variaciones en el segmento anterior del lóbulo superior izquierdo. No se observa derrame pleural. Corazón de tamaño normal, presenta imagen lineal subendocárdica hipodensa en la pared lateral medio-apical. Pericardio sin alteraciones. Calcificaciones coronarias. Grandes vasos mediastínicos de trayecto y calibre normales. Algunas placas ateromatosas calcificadas en el cayado aórtico y en la porción visible de la aorta abdominal. No se observan linfonodos mediastínicos aumentados de tamaño. Bocio con compromiso predominante del lóbulo tiroideo derecho, que se extiende aproximadamente 23 mm al tórax, desplazando suavamente la tráquea y el esófago, presenta algunas lesiones nodulares hipodensas. Esqueleto torácico sin evidencia de lesiones traumáticas ni destructivas. Deformidad de la unión condrocostal inferior izquierda. Quistes hepáticos de hasta 20 mm.

Impresión diagnóstica:
Bocio nodular intratorácico, de similar tamaño. Secuela de infarto de pared lateral en el VI. Ateromatosis aortocoronaria.